HALLAZGOS:
Vía aérea principal permeable. Pequeño traqueocele posterolateral derecho. Ha disminuido el compromiso pulmonar bilateral descrito en examen anterior, tanto en extensión como en el tipo de compromiso, actualmente sólo corresponde a tenue vidrio esmerilado periférico bilateral, con algunas bandas parenquimatosas en las bases, sin focos de condensación y a mínima dilatación bronquiolar en los lóbulos inferiores. Nódulo poligonal del lóbulo inferior derecho sin cambios. No se observa derrame pleural. Grandes vasos mediastínicos de calibre normal. Corazón de tamaño normal, no se observa derrame pericárdico. No se identificaron adenopatías. Sin lesiones óseas de carácter agresivo. Pequeños cálculos calcificados renales bilaterales de hasta 3 mm.

IMPRESIÓN DIAGNÓSTICA:
Disminución significativa del compromiso pulmonar bilateral. Nefrolitiasis bilateral no obstructiva.